Tomografía computada de tórax
Hallazgos: Tráquea y bronquios permeables, de calibre conservado. Leves cambios cicatriciales apicales bilaterales. Atelectasia parcial del LM, de aspecto cicatricial, asociado a bronquiectasias en el segmento lateral y en menor cuantía al segmento medial. Bronquiectasias cilíndricas leves en el LII. Nódulo en vidrio esmerilado ¿ en el LII, de 13 mm con centro de mayor densidad, sólido, de 6 mm de diámetro (imagen 93). Nódulo de 3 mm en el LSI (imagen 80). Atelectasias subsegmentarias basales. Superficies pleurales normales, sin derrame. Grandes vasos del mediastino ni de trayecto y calibre conservado. Aterosclerosis en la pared aórtica y en arterias coronarias. Corazón de tamaño normal. Leve derrame pericárdico. En el mediastino anterior, adyacente a la aorta ascendente, se observa una lesión polilobulada, de contornos bien definidos y densidad en rango líquido, sin calcificaciones, que contacta con el pericardio. Linfonodos hiliares y mediastínicos de tamaño normal. Algunos de ellos se observan calcificados, particularmente en la región hiliar izquierda. No se observan lesiones óseas.
Impresión: Nódulo pulmonar mixto en el LII (vidrio esmerilado con centro denso). Se sugiere controlar en 3 meses. Lesión mediastínica anterior de baja densidad, que puede corresponder a un quiste. Leves cambios fibrosos-cicatriciales apicales. Bronquiectasias en el LM y LII.